Tomografía computada de tórax

Hallazgos:
Vía aérea central permeable. No se observan focos de condensación ni nódulos sospechosos. Superficies pleurales sin alteraciones. Corazón de tamaño normal. No se observa derrame pericárdico. Grandes vasos mediastínicos de calibre normal. Origen común de tronco braquiocefálico derecho de AC izquierda como variante. No se observa adenopatías mediastínicas, hiliares ni axilares. Tiroides con leve aumento de tamaño y contornos globulosos, con pequeños nódulos hipodensos bilaterales de hasta 6 mm. Cambios degenerativos de la columna cérvico-dorsal. No se observan lesiones óseas destructivas.

Impresión:
Bocio y pequeños nódulos tiroideos.